INFORME DE TC DE TÓRAX

DESCRIPCIÓN DE HALLAZGOS:
Tráquea y bronquios de calibre normal, permeables. No se identifican lesiones nodulares pulmonares ni áreas de condensación. Superficies pleurales normales. Corazón de tamaño normal. Aorta torácica y arteria pulmonar de calibre conservado. No se identifican adenopatías mediastínicas ni hiliares. Linfonodos cervicales inferiores y axilares normales. Lesión nodular de 14 mm en la mama izquierda, tenuemente hiperdensa. No se identifican lesiones óseas.

IMPRESIÓN:
Neoplasia mamaria. Examen sin evidencias de compromiso intratorácico de su enfermedad base.